Informe de TC de tórax
Hallazgos: Arbol traqueo bronquial principal permeable. Pulmones adecuadamente insuflados, sin imágenes de condensación, ni nódulos pulmonares mayores a 4 mm. Superficies pleurales y pericárdicas sin alteraciones. Corazón de tamaño normal. Grandes vasos mediastínicos de trayecto y calibre conservado. Tronco de la arteria pulmonar mide 23 mm. No se identifican linfonodos mediastínicos ni hiliares aumentados de tamaño. Esqueleto óseo sin lesión traumática ni destructiva. Lesión hipodensa hepática de 15 mm en el segmento IV, pudiera corresponder a quiste. Hernia de la pared abdominal en la línea media supraumbilical con contenido adiposo.
Impresión: TC de tórax sin hallazgos significativos.